TC DE TÓRAX
HALLAZGOS: Vía aérea principal permeable. Bronquiectasias aisladas en el segmento medial del lóbulo medio con impactación mucosa. Algunos nódulos pulmonares bilaterales, de hasta 5 mm. No se observa derrame pleural. Grandes vasos mediastínicos de calibre conservado. Corazón de tamaño normal. Linfonodos mediastínicos e hiliares de tamaño normal.
IMPRESIÓN DIAGNÓSTICA: Examen sin hallazgos sugerentes de enfermedad neoplásica en el tórax. Bronquiectasias aisladas en el lóbulo medio. Pequeños nódulos pulmonares bilaterales de naturaleza indeterminada.